Informe de TC de tórax
Hallazgos: Árbol traqueo-bronquial principal permeable. Extenso foco de condensación en todos los segmentos basales del lóbulo inferior derecho, con algunas áreas en vidrio esmerilado vecinas de menor cuantía, asociado a disminución de volumen. Nódulo calcificado en segmento apicoposterior del lóbulo superior izquierdo de 6 mm, de aspecto benigno. Superficies pleurales y pericardio sin alteraciones. Corazón de tamaño normal. Válvula aórtica y mitral. Grandes vasos mediastínicos de trayecto y calibre normales. Placas ateroma parcialmente calcificado en arco aórtico y arterias coronarias. Algunos linfonodos subaórticos, paratraqueales inferiores, subcarinales e hiliares derechos de hasta 10 mm. Esqueleto torácico sin lesiones de aspecto agresivo. Suturas de esternotomía continúas.
Impresión: Extensos focos de condensación lobar inferior derecho, de aspecto infeccioso. Algunos linfonodos mediastínicos, de aspecto reactivo. Nódulo calcificado en el lóbulo superior izquierdo, de aspecto benigno.